Tomografía computada de tórax
Hallazgos: Vía aérea principal permeable. No se observa focos de condensación. Algunos nódulos pulmonares bilaterales, los de mayor tamaño en localización subpleural en segmento basal posterior del lóbulo inferior izquierdo de 10 mm. No se observa derrame pleural. Grandes vasos mediastínicos de calibre y trayecto conservados. Corazón de tamaño normal. Pequeña calcificación en el lóbulo tiroideo derecho. Linfonodos mediastínicos de tamaño normal.
Impresión diagnóstica: Nódulos pulmonares bilaterales de naturaleza indeterminada.